TOMOGRAFÍA COMPUTADA DE TÓRAX

HALLAZGOS:
Traquea y bronquios principales permeables, de calibre conservado. Enfisema paraseptal y centrolobulillar predominantemente en lóbulos superiores. Patrón en vidrio esmerilado de predominio en los lóbulos inferiores periférico y peribroncovascular. Nódulo calcificado de 2 mm en cisura menor, de aspecto benigno. Grandes vasos mediastínicos de calibre normal. La arteria pulmonar mide 23 mm, la aorta ascendente 32 mm y la descendente 26 mm. Calcificaciones parietales aórticas y de arterias coronarias. No se observan linfonodos mediastínicos, hiliares ni parietales aumentados de tamaño. Pericardio y pleura sin alteraciones. Corazón de tamaño normal. Estructura ósea sin alteraciones.

IMPRESIÓN DIAGNÓSTICA:
Enfisema pulmonar. Signos de enfermedad pulmonar intersticial asociada al tabaco (Neumonitis descamativa). Aterosclerosis aórtica y coronaria.